TC de tórax
Descripción de hallazgos: Examen técnicamente adecuado, con buena opacificación de la arteria pulmonar y sus ramas. Trombos parcialmente oclusivos que se originan en los segmentos distales de ambas arterias pulmonares extendiéndose a través de sus ramas lobares. Tronco de la arteria pulmonar de 25 mm de diámetro. Mayor tamaño del ventrículo derecho, con relación VD/VI > 1. Aorta de calibre normal. Ateromatosis mixta aórtica y de vasos supraaórticos. No se observan linfonodos mediastínicos aumentados de tamaño. Superficies pleurales y pericardio sin alteraciones. Árbol traqueo-bronquial principal permeable. Pólipo - secreción mucosa de la pared inferolateral derecha de la tráquea de hasta 11 mm. Panal de abeja asociado a retículo periférico de predominio en ambas bases, segmento lateral del lóbulo medio y língula. No observo focos de condensación ni derrame pleural. Espondilosis dorsal. Nódulo tiroideo del lóbulo izquierda con extensión intratorácica de hasta 25 mm. Pequeña hernia hiatal.
Impresión: Tromboembolismo pulmonar de ambas arterias pulmonares, con signos de sobrecarga derecha. Enfermedad pulmonar difusa con patrón UIP. Pólipo - Secreción mucosa traqueal. Nódulo en lóbulo tiroideo izquierdo para mejor caracterización estudiar con ecografía. Hernia hiatal.